Tomografía computada de tórax

Hallazgos:
Arbol traqueobronquial principal permeable. Pulmones poco insuflados, múltiples opacidades en bandas atelectásicas en ambos lóbulos inferiores. No observo nódulos ni masas pulmonares. Derrame pleural izquierdo de leve cuantía, sin realce en las hojas pleurales. En el mediastino no observo adenopatías. Aorta y arteria pulmonar de calibre normal. Corazón de tamaño normal, no hay alteraciones pericárdicas.

Impresión:
Derrame pleural izquierdo de leve cuantía. Atelectasias bibasales.